TOMOGRAFÍA COMPUTADA DE TÓRAX
HALLAZGOS: Arbol tráqueo bronquial principal permeable. En el parénquima pulmonar se advierte nódulo de 2 mm. en el lóbulo medio, sin variaciones. Se advierte una imagen nodular de 3 mm. en el segmento anterior del lóbulo superior izquierdo, que impresiona corresponder a contenido endobronquial, no estaba presente en el estudio previo. Hay bandas de aspecto atelectásico en ambas bases pulmonares. En el presente control existe derrame pleural bilateral, de mayor magnitud que en el estudio previo y mayor a izquierda. Leve derrame pericárdico, mayor que en el estudio previo. No observo adenopatías mediastínicas. Corazón de tamaño normal. Aorta de la arteria pulmonar permeable y de calibre normal. No observo neumotórax. Reservorio de quimioterapia en pared torácica superior izquierda, catéter con extremo distal a nivel de la vena cava superior.
IMPRESIÓN DIAGNÓSTICA: Control de Ca gástrico, aparición de derrame pleural a izquierda y leve aumento del derrame pleural derecho. Aumento del derrame pericárdico. Nódulo del lóbulo medio, estable. Atelectasias bibasales.